INFORME DE TC DE TÓRAX

HALLAZGOS:
Artefacto de movimiento respiratorio, que degrada la calidad de la imagen, especialmente de estructuras vasculares subsegmentarias. Buena opacificación de la arteria pulmonar y sus ramas centrales. Defecto de llene en rama para el segmento medial del lóbulo medio, compatible con trombo. Tronco de la arteria pulmonar de 27 mm de diámetro. Cámaras cardiacas de tamaño conservado, con relación VD / VI menor a 1. Aorta de calibre y trayecto conservados. Ateromatosis aórtica, con placas de superficie irregular. Linfonodos mediastínicos menores de 10 mm de diámetro. Engrosamiento parietal del esófago proximal asociado a moderada cantidad de gas mediastínico y en partes blandas supraclaviculares y de la región cervical izquierda, con un aparente trayecto lineal de gas desde el esófago. Derrame pleural bilateral de moderada cuantía, de densidad líquida, mayor a derecha. Imágenes irregulares hiperdensas en la región apical izquierda, sin una clara comunicación con estructuras vasculares, inespecíficas, pudieran ser de origen pleural. Árbol tráqueo bronquial principal permeable. Focos de condensación y atelectasia de gran parte de los lóbulos inferiores. Opacidades en vidrio esmerilado y de relleno alveolar de distribución en parche y predominio peribroncovascular en lóbulos superiores y lóbulo medio. Leve engrosamiento septal y del intersticio axial pulmonar bilateral. Acuñamiento de cuerpo vertebral T12. Gastrostomía, impresiona bien posicionada. Gas lineal ramificado en el lóbulo hepático izquierdo, que puede corresponder a aerobilia o gas portal, correlacionar con antecedentes clínicos.

IMPRESIÓN DIAGNÓSTICA:
Tromboembolismo pulmonar segmentario derecho, sin signos de sobrecarga ventricular. Foco de condensación y opacidades en vidrio esmerilado y de relleno alveolar multifocales, posiblemente de naturaleza inflamatoria- infecciosa. Derrame pleural bilateral. Engrosamiento parietal esofágico de aspecto neoplásico, con signos de perforación dados por neumomediastino y enfisema de partes blandas cervicotorácicas izquierdas. Signos de edema intersticial pulmonar bilateral.